TC de tórax

Descripción de hallazgos:
Tráqueo y bronquios principales permeables, con algunas secreciones en su lumen. Pulmones hiper insuflados, no se observan imágenes de condensación. Persiste opacidad triangular de 3 mm con aspecto de linfonodo en el segmento anterior del lóbulo superior derecho. No se observa derrame pleural. Corazón de tamaño normal. Pericardio sin alteraciones. Grandes vasos mediastínicos de trayecto y calibre normal. Placas ateromatosas aórticas. No se observa linfonodos mediastínicos aumentados de tamaño. Esqueleto torácico sin lesiones óseas destructivas.

Impresión:
Sin evidencia de diseminación torácica de su enfermedad conocida.